Informe de TC de tórax

Hallazgos:
Examen técnicamente adecuado, con buena opacificación de la arteria pulmonar y sus ramas. No se observan defectos de llene en el árbol arterial pulmonar compatibles con trombos. Tronco de la arteria pulmonar de 28mm de diámetro. Cámaras cardiacas de tamaño conservado, con relación VD/VI < 1. Grandes vasos mediastínicos sin alteraciones. Linfonodo mediastínico hiliar derecho de 32 x 15 mm de diámetro. Moderado derrame pleural bilateral, mayor a izquierda Pericardio sin alteraciones. Árbol traqueo-bronquial principal pemeable. Pulmón derecho normalmente insuflado, a izquierda hipoinsuflado. Se identifican opacidades en vidrio esmerilado bilateral de ubicación preferente peribroncovascular mayor a derecha, con algunas áreas con árbol en brote ipsilateral, sugerente de edema pulmonar con probable sobreinfección. Atelectasia del lóbulo inferior izquierdo y atelectasias subsegmentarias basales derechas. Esqueleto torácico sin lesiones traumáticas ni infiltrativas evidentes. Calcificación de cartílagos costales.

Impresión:
Examen sin evidencias de tromboembolismo pulmonar. Los hallazgos descritos pueden estar en contexto de edema pulmonar, con algunos signos de infección inicial, asociado a derrame pleural bilateral, mayor a izquierda. Adenopatía hiliar derecha.